Informe de TC de tórax
Descripción de hallazgos: Las paredes del reservorio de estomago ascendido prácticamente no son visibles y este se observa comunicado ampliamente hacia cavidad pleural derecha con contenido hidroaéreo en interior, con pig tail en colección aérea anterior. Se mantiene derrame pleural a derecha encapsulado, con pigtail en su interior. Ha disminuido levemente de tamaño la colección aérea en mediastino superior. Condensación del segmento superior del LID y bandas atelectasicas bibasales sin variacion. Árbol tráqueo-bronquial principal permeable. Grandes vasos mediastínicos de trayecto y calibre normal. Vía venosa central en vena cava superior. No se observa linfonodos mediastínicos aumentados de tamaño. Corazón de tamaño normal. Sonda enteral en estomago.
Impresión: Fistula gastropleural derecha .